TOMOGRAFÍA COMPUTADA DE TÓRAX
HALLAZGOS: Tráquea y grandes bronquios permeables, de calibre normal, no hay bronquiectasias. No observo nódulos pulmonares sospechosos. Un nódulo ovalado de 4 mm en lóbulo inferior izquierdo (imagen 194) con características de linfonodo típico. Corazón y grandes vasos mediastino de calibre y trayecto normal, no hay adenopatías mediastínicas. Superficies pleurales, pericardio sin alteraciones. No se demostró lesiones óseas destructivas.
IMPRESIÓN: Sin evidencia de diseminación torácica.